INFORME DE TC DE TÓRAX
DESCRIPCIÓN DE HALLAZGOS: Árbol traqueo-bronquial principal permeable. Pulmones adecuadamente insuflados, sin imágenes de condensación. Opacidades micronodulares en vidrio esmerilado mal definidas en la periferia de los lóbulos superiores, posiblemente por bronquiolitis respiratoria. Opacidad nodular subsólida mal delimitada de 13 mm en el segmento superior del lóbulo inferior izquierdo (imagen 189), con un componente quístico de más del 50%. Nódulo subsólido en vidrio esmerilado de 6 mm en segmento apical de lóbulo superior derecho (imagen 84, serie 5). Nódulos sólidos de 5 mm subpleural en segmento basal posterior de lóbulo inferior derecho (imagen 291, serie 5), en segmento lateral del lóbulo medio (imagen 233) y de 3 mm en la língula (imagen 235). Superficies pleurales y pericardio sin alteraciones. Corazón de tamaño normal. Grandes vasos mediastínicos de trayecto y calibre normales. Placas de ateroma hipodensas en aorta descendente. Linfonodo retrocrural derecho de 9 mm. No se observa otros linfonodos mediastínicos aumentados de tamaño. Escaso tejido tímico en mediastino anterior. Esqueleto torácico sin lesiones traumáticas ni infiltrativas evidentes. Lesión de estirpe lipomatosa, tabicada, con fina pared, ubicada en el plano muscular de la pared torácica lateral derecha de 89 x 41 x 57 mm en sentido anteroposterior, axial y coronal.
IMPRESIÓN: Opacidad nodular subsólida del lóbulo inferior izquierdo sospechosa de una lesión neoplásica. Pequeños nódulos subsólido en lóbulo superior derecho y sólidos bilaterales, de naturaleza indeterminada. Lesión de estirpe lipomatosa en pared torácica derecha. Ateromatosis aórtica.